Informe de TC de tórax
Hallazgos: Árbol traqueobronquial principal permeable. No se observan imágenes de condensación. Pequeño nódulo de 4 mm en el segmento basal lateral del lóbulo inferior derecho, de aspecto poligonal, sugerente de linfonodo intrapulmonar (Imagen 254). No se observan otros nódulos sospechosos. Derrame pleural izquierdo laminar. Corazón de tamaño normal. Grandes vasos mediastínicos de calibre trayecto normales. Algunas placas ateromatosas calcificadas en el arco aórtico. No se observan linfonodos mediastínicos ni hiliares aumentadas tamaño. No se observan lesiones óseas traumáticas ni destructivas. Lesión quística retrocrural izquierda de pared fina, de 47 x 38 mm, adyacente al hiato aórtico, de contorno bien delimitado que contacta con la superficie diafragmática, la pared aórtica y el esófago inferior. El esófago levemente rechazado hacia anterior y derecha. La región inferior del quiste se encuentra adyacente al quiste abdominal, sin una clara comunicación con este. Pequeñas hernias de Bochdalek bilateral, con contenido graso.
Impresión diagnóstica: Quiste retrocrural izquierdo que posiblemente corresponde a un pseudoquiste pancreático. Examen sin otros hallazgos patológicos.